INFORME DE TC DE TÓRAX

HALLAZGOS:
Árbol traqueo bronquial principal permeable. Áreas de vidrio esmerilado y reticulares, de distribución parcheada, periférica, medio - superiores, algunas con respeto lobulillar, asociadas a bronquiectasias y bronquiolectasias por tracción y bandas subpleurales bilaterales. No se observa panalización. Pequeño foco de condensación subpleural en el segmento medial del lóbulo medio. No se observan nódulos pulmonares sospechosos. Superficies pleurales y pericardio sin alteraciones. Grandes vasos mediastínicos de calibre y trayecto normales. Calcificaciones parietales en aorta ascendente, arco aórtico, aorta descendente, aorta abdominal y arteria renal izquierda. Corazón de tamaño conservado. No se observa derrame pericárdico. Extensas calcificaciones en arterias coronarias. No se observan linfonodos mediastínicos aumentados de tamaño. Múltiples imágenes redondeadas hipodensas en todo el esqueleto torácico, especialmente en los cuerpos vertebrales.

IMPRESIÓN:
Los hallazgos descritos en el parénquima pulmonar sugieren la evolución de una neumonía viral. Ateromatosis aortocoronaria. Lesiones hipodensas difusas en el esqueleto torácico, inespecíficas.